INFORME DE TC DE TÓRAX

HALLAZGOS:
Tráquea y bronquios principales permeables. Pulmones sin focos de condensación. Múltiples nódulos pulmones menores a 2 mm. bilaterales. Nódulo de 4 mm. medial del lóbulo inferior derecho (imagen 234). Pleura y pericardio sin alteraciones. Corazón de tamaño normal. Grandes vasos mediastínicos de calibre normal. Linfonodos mediastínicos e hiliares menores a 10 mm. Linfonodos esofágicos inferiores de hasta 6 mm. En mediastino antero-superior se identifica aumentado de tamaño, de forma normal, sin imágenes nodulares. No se observan lesiones óseas destructivas.

IMPRESIÓN DIAGNÓSTICA:
Nódulos pulmonares bilaterales de hasta 4 mm., de naturaleza indeterminada, no evidentes en estudio previo. Aumento de volumen de la glándula tímica, impresiona corresponder a hiperplasia tímica, sin cambios respecto a estudio previo.